Hallazgos: Árbol traqueo-bronquial principal permeable. Quiste de 5 mm del segmento posterior del lóbulo superior derecho. No se observan imágenes de condensación ni nódulos sospechosos. Superficies pleurales y pericardio sin alteraciones. Corazón de tamaño normal. Grandes vasos mediastínicos de trayecto y calibre normales. Aterosclerosis de troncos supraaórticos y arterias coronarias. No se observan linfonodos mediastínicos aumentados de tamaño. Esqueleto torácico sin lesiones traumáticas ni infiltrativas evidentes.
Impresión diagnóstica: Examen sin hallazgos sugerentes de diseminación en el tórax.